TC de tórax
Hallazgos: Vía aérea principal permeable. No se observa focos de condensación ni nódulos pulmonares de carácter sospechoso. Tampoco derrame pleural. Grandes vasos mediastínicos permeables y de calibre normal. Corazón de tamaño normal, no se observa derrame pericárdico. Muy pequeña hernia hiatal por deslizamiento. No se identifican adenopatías hiliares ni mediastínicas según criterio de tamaño. Sin lesiones óseas de carácter agresivo.
Impresión diagnóstica: Pequeña hernia hiatal.